Tomografía computada de tórax
ANTECEDENTES CLINICOS: Ca neuroendocrino ganglionar retroperitoneal Árbol tráqueo-bronquial principal permeable. Nódulo de 4,8 mm de diámetro en el segmento ápico-posterior del lóbulo superior izquierdo. Nódulo de 4,9 mm de diámetro en el segmento superior del lóbulo inferior derecho. Nódulo de 3,8 mm de diámetro en el segmento basal posterior del lóbulo inferior izquierdo. No se observa linfonodos mediastínicos aumentados de tamaño. Árbol tráqueo-bronquial principal permeable. Estructuras vasculares mediastínicas sin alteraciones. No se observa linfonodos mediastinicos aumentados de tamaño. Cámaras cardíacas de tamaño normal. Catéter de quimioterapia con su extremo distal en vena cava superior.
Impresión: Pequeños nódulos pulmonares de naturaleza indeterminada en los segmentos mencionados.